HALLAZGOS:
Tráquea y bronquios principales permeables, con algunas secreciones que se modifican con la tos. Engrosamiento de las paredes bronquiales en segmentos inferiores. El parénquima pulmonar muestra moderado enfisema centrolobulillar, difuso y bilateral, con mayor compromiso de los lóbulos superiores. En el segmento lateral del lóbulo medio hay un nódulo de 5 mm de diámetro, que impresiona corresponder a un linfonodo. No se observan focos de condensación. Grandes vasos mediastínicos de calibre y trayecto normales. La arteria pulmonar mide 27 mm. Ateromatosis cálcica aorto-coronaria. Corazón de tamaño normal. No se observa derrame pericárdico. No se visualizan adenopatías mediastínicas, hiliares ni parietales. No hay derrame pleural ni neumotórax. Espondilosis y discopatía degenerativa dorsal, sin otros hallazgos relevantes que consignar. Glándula tiroides aumentada de tamaño, de aspecto multinodular.

IMPRESIÓN:
Moderado enfisema pulmonar. Ateromatosis cálcica aorto-coronaria. Bocio multinodular.